Tomografía computada de tórax

Hallazgos:
Vía aérea principal permeable. No se observa imágenes de condensación ni nódulos pulmonares mayores de 4 mm. Superficies pleurales sin alteraciones. No se observa derrame pleural. Corazón de tamaño conservado. Pericardio normal. Grandes vasos mediastínicos del trayecto y calibre normales. Ateromatosis calcificada aórtica. No se observa linfonodos mediastínicos aumentado de tamaño. Esqueleto torácico sin lesiones traumáticas ni destructivas. Espondilosis dorsal multisegmentaria. Persiste nódulo hipodenso en el istmo tiroideo de 11 mm, sin cambios.

Impresión:
Examen sin evidencia de diseminación torácica de primario conocido. Ateromatosis aórtica calcificada.